Tomografía computada de tórax

Antecedentes:
Tabaquismo 45 paquetes año.

Descripción de hallazgos:
Via aérea principal permeable, con engrosamiento bronquial difuso. Leve dilatación bronquial cilíndrica bilateral. No se observa imágenes de condensación. Nódulo sólido de 4 mm en el segmento basal lateral del lóbulo inferior izquierdo (imagen 209). No se observa nódulos de morfología sospechosa. Trazas de enfisema de centrolobulillar y leve enfisema paraseptal. Atelectasias lineales en ambas bases pulmonares y cisura accesoria en el lobulo superior derecho. Corazón de tamaño normal. Superficies pleurales sin alteraciones. Pericardio fino. Grandes vasos mediastínicos de trayecto y calibre normales. Tronco de la arteria pulmonar de 26 mm de diámetro. Ateromatosis aorto-coronaria y de troncos supraaórticos calcificada. No se observa linfonodos mediastínicos aumentado de tamaño. Esqueleto torácico sin lesiones traumáticas ni destructivas. Hernias diafragmáticas posteriores con contenido adiposo, mayor a derecha, sin signos de complicación. Imagen nodular de densidad líquida en el tercio superior del riñón izquierdo, probablemente quística.

Impresión diagnóstica:
Leve enfisema pulmonar. Ateromatosis aórtico-coronaria y troncos supraaórticos. Algunas bronquiectasias bilaterales.